Tomografía computada de tórax
Descripción de hallazgos: Árbol traqueo-bronquial principal permeable. Pulmones sin imágenes de condensación ni nódulos sospechosos. Bandas atelectásicas subsegmentarias derechas, sin cambios. No se observa derrame pleural ni neumotórax. Corazón de tamaño normal. Pericardio sin alteraciones. Vasos mediastínicos de trayecto conservado, persiste dilatación del sistema ácigos y hemiácigos. Placas ateromatosas aórticas. No se reconocen adenopatías mediastínicas. Persiste el defecto herniario de la región posterior del hemidiafragma derecho, con ascenso de tejido adiposo y parte del riñón ipsilateral Nódulo tiroideo izquierdo de 20 mm, sin cambios. Esqueleto torácico sin lesiones óseas traumáticas ni destructivas.
Impresión: Hernia diafragmática posterior derecha, sin cambios ni signos de complicación. Atelectasias subsegmentarias basales derechas. Nódulo tiroideo izquierdo sin cambios. Ateromatosis aórtica.